INFORME DE TC DE TÓRAX
HALLAZGOS: Árbol traqueo-bronquial principal permeable. No se observan imágenes de condensación. Nódulo sólido de 4 mm en segmento superior del lóbulo inferior izquierdo (imagen 133), ovalado y adyacente a la cisura. Abundantes nódulos densamente calcificados bilaterales, benignos. Superficies pleurales y pericardio sin alteraciones. Corazón de tamaño normal. Grandes vasos mediastínicos de trayecto y calibre normales. No se observan linfonodos mediastínicos aumentados de tamaño. Esqueleto torácico sin lesiones.
IMPRESIÓN DIAGNÓSTICA: Pequeño nódulo sólido en el segmento superior del lóbulo inferior izquierdo, con características de posible linfonodo. Nódulos pulmonares calcificados bilaterales, benignos.